TC de tórax
Hallazgos: Tráquea y bronquios principales permeables. Tubo de traqueostomía a 25 mm. de la carina. Se observa a nivel del origen del bronquio fuente izquierdo una imagen nodular de bordes convexos, que impresiona corresponder a secreción. Focos parchados en vidrio esmerilado y de relleno alveolar de predominio en los segmentos posterior del lóbulo superior derecho y en lóbulo medio. Atelectasias bibasales secundarias a moderado derrame pleural bilateral. Nódulo calcificado de 4 mm. en el segmento lateral del lóbulo medio, benigno. No se observan nódulos pulmonares de aspecto sospechoso. Superficies pleurales lisas. Grandes vasos mediastínicos de calibre y trayecto normal. La aorta ascendente mide 25 mm. y el tronco de la arteria pulmonar 24 mm. Corazón de tamaño normal. Leve derrame pericárdico. No se observan Linfonodos mediastínicos aumentados de tamaño. Catéter subclavio izquierdo con extremo distal en vena cava superior. No se observan lesiones óseas destructivas.
Impresión: Opacidades parenquimatosas multifocales compatible con bronquiolitis. Derrame pleural bilateral. Leve derrame pericárdico.